Informe de TC de tórax
Descripción de hallazgos: Árbol tráqueo-bronquial principal de calibre normal y permeable. Extenso infiltrado pulmonar bilateral en vidrio esmerilado, de predominio perihiliar y hacia los vértices, que se acompaña de engrosamiento septal e imágenes en árbol en brote. Áreas de enfisema paraseptal de predominio en vértices. Atelectasia subsegmentaria basal derecha. Focos de condensación en los segmento basal lateral del lóbulo inferior izquierdo y lingular. Derrame pleural bilateral, mayor a derecha. Aorta toráxica, troncos arteriales supra aorticos y arteria pulmonar de calibre normales y permeables, con extensa ateromatosis calcificada de su pared. Corazón aumentado de tamaño, sin derrame pericardico. No se observa linfonodos mediastínicos mayores a 10 mm.
Impresión: Los hallazgos descritos en relación al parénquima pulmonar pueden estar en el contexto de una neumonia multilobar. No se puede descatar focos de hemorragia alveolar o edema. Correlacionar con clínica. Focos de condensación en los segmento basal lateral del lóbulo inferior y lingular izquierdo. Atelectasia subsegmentaria basal derecha. Enfisema paraseptal. Derrame pleural bilateral, mayor a derecha. Ateromatosis calcica de aorta. Cardiomegalia.